Informe de TC de tórax

Descripción de hallazgos:
Árbol traqueo-bronquial principal permeable. Pulmones adecuadamente insuflados, sin imágenes de condensación ni nódulos sospechosos. Pequeños granulomas calcificados. Imágenes en vidrio esmerilado asociado a bandas fibrosas en segmento medial de lóbulo inferior derecho, que impresiona estar en relación a cambios degenerativos de columna dorsal. Superficies pleurales y pericardio sin alteraciones. Corazón de tamaño normal. Grandes vasos mediastínicos de trayecto y calibre normales. Ateromatosis aórtica marginal. No se observan linfonodos mediastínicos aumentados de tamaño. Esqueleto torácico sin lesiones. Cambios degenerativos de columna vertebral dorsal baja.

Impresión:
Examen sin evidencias de diseminación torácica. Ateromatosis aórtica.